HALLAZGOS: Raíz aórtica de diámetros dentro de límites normales. Válvula aórtica de morfología tricúspide, con severa calcificación de sus velos, que limita su un normal apertura. (Score de Calcio de 2339 Unidades de Agatston). Dilatación de la aorta torácica ascendente, que alcanza un diámetro máximo de 41 mm. No se identifican flap de disección ni hematomas murales. Discreta ateromatosis cálcica en la aorta torácica descendente. Medidas de la raíz aórtica y aorta ascendente: Anillo: 16,8 x 22,4 mm. Porción sinusal: 29,8 x 29,9 x 29,3 mm. Unión sino tubular 30,6 x 29 mm. Aorta ascendente proximal máximo: 41,2 x 40,7mm Aorta ascendente distal máximo: 31,7 mm (previo al origen de los troncos supraaórticos). Restantes segmentos de la aorta torácica de calibre normal. Mide a nivel del cayado 27 mm, en istmo aórtico 25 mm y en aorta descendente 24 mm. Corazón de tamaño normal. La pared septal mide hasta 12 mm. Calcificaciones en vasos coronarios. Algunas calcificaciones en el plano del anillo valvular mitral. Troncos supraaórticos permeables, de calibre conservado, observándose elongados, particularmente ambas arterias carótidas comunes. Origen común de AC común izquierda con el tronco braquiocefálico como variante. Tronco de la arteria pulmonar de calibre normal. Pericardio fino. No se observa derrame pleural. Vía aérea central permeable. No se identifican imágenes de condensación. Atelectasia subsegmentaria lingular y subsegmentaria en segmento ápico posterior del lóbulo superior izquierdo, donde se observan algunas bronquiolectasias. Trazas de enfisema en ambos lóbulos superiores, asociado a leve retículo periférico subpleural fino. No se observa panalización Linfonodos calcificados en mediastino. No se observan linfonodos mediastínicos mayores de 10mm. Esqueleto torácico sin lesiones de aspecto destructivo ni infiltrativo evidentes. En segmentos visualizados del abdomen se identifican algunas imágenes de aspecto quístico, corticales renales bilaterales y en el lóbulo hepático derecho.
IMPRESIÓN: Esclerosis cálcica valvular aórtica. Leve dilatación de la aorta ascendente. Raíz aórtica de calibre conservado. Ateromatosis aortocoronaria y elongación de troncos supraaórticos. Leve enfisema pulmonar y opacidad reticulares, posiblemente en un contexto de enfermedad por hábito tabáquico.